Informe de TC de tórax
Hallazgos: Árbol tráqueo-bronquial principal permeable. Grandes vasos mediastínicos de trayecto y calibre normal. Pulmones bien insuflados, sin imágenes de condensación. Dos nódulos ubicados en el segmento basal anteromedial del LII, de 4 y 5 mm. Nódulo de base pleural en el segmento basal lateral del LII. de 6 mm. Nódulo plano en la cisura menor, de 6 mm. No se observa derrame pleural. No se observa linfonodos mediastínicos aumentados de tamaño. Corazón de tamaño normal.
Impresión diagnóstica: Nódulos pulmonares de naturaleza indeterminada.